Informe de TC de tórax

Hallazgos:
Artefacto de movimiento que degrada la calidad de la imagen. Examen técnicamente adecuado, con buena opacificación de la arteria pulmonar y sus ramas. Defecto de llene central en la rama arterial pulmonar del segmento basal posterior derecho. Tronco de la arteria pulmonar de 22 mm de diámetro. Cámaras cardiacas de tamaño conservado, con relación VD/VI mayor 1. Grandes vasos mediastínicos sin alteraciones. No se observan linfonodos mediastínicos aumentados de tamaño. Superficies pleurales y pericardio sin alteraciones. Árbol traqueo-bronquial principal permeable. Pequeñas opacidades basales bilaterales, posiblemente pequeñas atelectasias. Esqueleto torácico sin lesiones.

Impresión diagnóstica:
Tromboembolismo pulmonar agudo segmentario con leves signos de sobrecarga derecha. Pequeñas atelectasias basales bilaterales.